Informe de TC de tórax
Descripción de hallazgos: Prótesis valvular aórtica bien posicionada. Orígenes de arterias coronarias permeables. Aorta ascendente mide 38 mm sin alteraciones parietales. Arco aórtico de aspecto conservado. Cubriendo la aorta descendente torácica se observa una endoprótesis, con estructura continua, excluyendo una parte del lumen aneurismático donde no se observa flujo residual ni evidencias de filtración. Troncos supraaórticos permeables. Arteria pulmonar de calibre normal y permeable en segmentos proximales. Sutura de alambre del esternón continua. Corazón de tamaño conservado. Traquea y bronquios principales permeables, leve enfisema pulmonar y atelectasias lineales en ambas bases pulmonares.
Impresión diagnóstica: Control de aneurisma tratado con endoprótesis, que no muestra evidencias de complicación a nivel torácico. Leve enfisema.